TC de tórax
Descripción de hallazgos: Tráquea y grandes bronquios permeables. Parénquima pulmonar adecuadamente insuflado, sin áreas de condensación, ni nódulos sospechosos. Nódulo de 3 mm en lóbulo superior derecho (imagen 64) con características de posible linfonodo. Aisladas imágenes de impactación mucosa bronquial. La superficie de la pleura y el pericardio no muestran alteraciones. Corazón y vasos mediastínicos de calibre y trayecto normales. No se demostró adenopatías hiliares, ni mediastínicas. En cuanto a estructura ósea no se demostró lesiones destructivas.
Impresión: Sin evidencia de diseminación torácica.